HALLAZGOS: Disminución de tamaño de la masa del lóbulo superior izquierdo, mide 36 mm de diámetro en el mismo eje, medido previamente. Nódulos pulmonares sin variaciones. Superficies pleurales normales. Leve dilatación de aorta ascendente. Linfonodos mediastínicos sin variaciones.
IMPRESIÓN: Leve disminución de la masa pulmonar del lóbulo superior izquierdo. INFORME PACIENTE PROTOCOLO SEGÚN RECIST LESIONES TARGET Nº Órgano Subsitio Medidas (mm) 1 Pulmón LSI 36 2 LESIONES NO TARGET Nº Órgano Subsitio 1 PULMON LID Presente Ä 2 PULMON LID Presente Ä 3 PULMON LM Presente Ä 4 PULMON LII Presente Ä 5 Presente Ä Ausente Ä 6 Presente Ä Ausente Ä 7 Presente Ä Ausente Ä 8 Presente Ä Ausente Ä 9 Presente Ä Ausente Ä 10 Presente Ä Ausente Ä LESIONES NUEVAS Nº Órgano Subsitio Medidas (mm) 1 2 3